Tomografía computada de tórax
Hallazgos: Se logra un adecuado contraste a nivel de la arteria pulmonar y de ramas segmentarias. Se observan defectos de llene sugerentes de trombos en rama segmentarias basal posterior del lóbulo inferior derecho y posterior del lóbulo superior derecho y segmento superior de la língula y segmento basal-lateral del lóbulo inferior izquierdo. La arteria pulmonar a nivel de su bifurcación es de calibre normal, mide 26 mm. Cámaras cardíacas de tamaño normal, sin desviación del septo y con relación ventrículo derecho - ventrículo izquierdo, menor a 1. Árbol tráqueo-bronquial principal permeable. Aorta de calibre y trayecto normal, permeable con placas ateromatosas calcificadas. Pulmones adecuadamente insuflados. Bandas atelectásicas subsegmentarias bibasales. No se observa derrame pleural ni neumotórax. Pequeña hernia de tejido adiposo diafragmática posterior lateral derecha, sin signo de complicación. No se observa linfonodos mediastínicos mayores de 10 mm. Escaso engrosamiento intersticial de tipo reticular basal izquierdo, asociado a escaso enfisema paraseptal.
Impresión: Tromboembolismo pulmonar segmentario bilateral, sin signo de sobrecarga derecha. Escaso engrosamiento intersticial basal izquierdo. Bandas atelectásicas subsegmentarias bibasales. Ateromatosis cálcica de aorta. Hernia de Bochdalek derecha.